INFORME DE TC DE TÓRAX
HALLAZGOS: Vía aérea principal permeable. No se observa focos de condensación. Numerosos nódulos pulmonares bilaterales sólidos de distribución al azar, de distintos tamaños, algunos confluentes, otros cavitados, los mayores en un conglomerado en el segmento basal posterior del lóbulo inferior derecho de 27 mm. Tiroides con pequeños nódulos hipodensos bilaterales. No se observa derrame pleural ni pericárdico. Grandes vasos mediastínicos permeables y de calibre normal. Finas calcificaciones parietales en el arco aórtico. Corazón de tamaño normal. No se observa linfonodos mayores de 10 mm. Sin lesiones óseas de carácter agresivo. Masa hipodensa en el hilio hepático asociada a dilatación de la vía biliar intrahepática, especialmente a izquierda y de edema perivesicular, con algunas adenopatías en el ligamento gastrohepático, concordantes con el antecedente clínico.
IMPRESIÓN DIAGNÓSTICA: Nódulos pulmonares bilaterales compatibles con implantes secundarios. Pequeños nódulos tiroideos.